Hallazgos:
Árbol traqueo-bronquial principal permeable. Pulmones adecuadamente insuflados, sin imágenes de condensación ni nódulos. Escasas areas paraseptales de atenuación disminuída , compatibles con enfisema. Superficies pleurales y pericardio sin alteraciones. Corazón de tamaño normal. Grandes vasos mediastínicos de trayecto y calibre normales. El tronco de la arteria pulmonar mide 25mm. Arteria aorta ascendente mide 34mm y su porción descendente mide 29mm. Calcificaciones parietales Aorticas. Nódulo tiroideo hipodenso de 8,7mm en lóbulo izquierdo Adenopatía paraesternal en cadena mamaria interna izquierda de 9 mm, que en estudio previo medía unos 4 mm. Cuerpos vertebrales de T5, T9 y T12 muestran lesiones escleróticas, mas evidentes que en estudio previo.

Impresión:
Adenopatía mamaria interna izquierda, de mayor tamaño que en estudio previo. Mínimo enfisema pulmonar. Nódulo tiroideo izquierdo. Ateromatosis Aórtica. Implantes oseos con mayor esclerosis que en estudio previo.